Hallazgos: Árbol traqueo-bronquial principal permeable. Nódulo pulmonar de 5 mm, en el segmento anterior de lóbulo superior derecho (imagen 90), sin cambios respecto a 2017 y que ya estaba presente en estudio de 2011, actualmente presenta calcificación parcial e impresiona benigno dado su evolución. No han aparecido otros nódulos. Enfisema centrolobulillar confluente y con distorsión del parénquima hacia las regiones apicales de ambos lóbulos superiores. enfisema paraseptal sustancial. Áreas de mayor transparencia del parénquima pulmonar asociadas a diminución de la representación de estructuras vasculares, sugerentes de bronquiolitis constrictiva, sin cambios significativos. Bronquiectasias cicatriciales y banda retráctiles parcialmente calcificada en el lóbulo superior derecho,. Sin cambios. Otras bandas atelectásicas y bronquiectasias también se observan en el lóbulo medio y língula. Granulomas calcificados bilaterales. No se observa derrame pleural. Corazón de tamaño normal. Pericardio sin alteraciones. Grandes vasos mediastínicos de trayecto y calibre conservados. Placas ateromatosas calcificadas en aorta, coronarias y en vasos supraaórticos. No se observa linfonodos mediastínicos aumentados de tamaño. Esqueleto torácico sin lesiones agresivas, con cambios degenerativos de la columna dorsolumbar.
Impresión: Nódulo pulmonar derecho, probablemente benigno. Moderado a severo enfisema pulmonar bilateral y signos de bronquiolitis constrictiva, estables. Atelectasias y bronquiectasias cicatriciales en lóbulos superior derecho y língula, sin cambios.. Ateromatosis aorto-coronaria y de vasos supraaórticos.